Informe de TC de tórax
Descripción de hallazgos: Árbol tráqueo-bronquial principal permeable. Secreciones filantes que se modifican con tos. Grandes vasos mediastínicos de trayecto y calibre normal. Enfisema cetrolobulillar difuso y paraseptal de predominio en los lóbulos superiores. Bulas en ápices pulmonares, la mayor de ellas en LSD Opacidades centrolobulillares en vidrio esmerilado en segmentos basales del LID. Los nódulos pulmonares solidos en control no han variado. En particular los nódulos del lóbulo inferior derecho e izquierdo de 5 y 4 mm de diámetro respectivamente (imagen 104, 116). En el segmento apical del LSD ha aparecido un nódulo en vidrio esmerilado de 6 mm de diámetro (imagen 33) Corazón de tamaño normal. No se observan linfonodos aumentados de tamaño. No se observa derrame pleural. Glándula tiroidea prominente difusa.
Impresión: Nódulos pulmonares solidos estables al comparar con estudio anterior. Nodulo subsolado de reciente aparición en LSD. Moderado enfisema pulmonar. Opacidades en vidrio esmerilado centrolobulillares en segmentos basales del LID, posiblemente de origen inflamatorio.